Hallazgos: Árbol traqueo bronquial principal permeable. Adecuada insuflación pulmonar, sin imágenes de condensación ni nódulos sospechosos. Superficies pleurales y pericardio sin alteraciones. Corazón de tamaño normal. Calcificación de arterias coronarias. Grandes vasos mediastínicos de trayecto y calibre normales. No se observa linfonodos mediastínicos aumentados de tamaño. Esqueleto torácico sin lesiones traumáticas ni destructivas. Nódulo hipodenso en lóbulo tiroideo izquierdo de 10 mm.
Impresión diagnóstica: Examen sin signos de diseminación intratorácica. Ateromatosis coronaria. Nódulo tiroideo izquierdo.